HALLAZGOS:
Aorta de calibre normal, permeable, con múltiples placas de ateroma calcificadas especialmente a nivel del arco. Defecto de llene hipodenso en aspecto más defálico y posterior del arco aórtico , de pequeño tamaño, adyacente a gruesas placas cálcicas, sugerente de corresponder a trombo de aspecto tomográfico antiguo. No se observan imágenes sugerentes de disección, hematoma intramural agudo o ulceras penetrantes. Arteria pulmonar permeable, de calibre normal, sin defectos de llene sugerentes de tromboembolismo pulmonar. Leve aumento de tamaño cardiaco. Calcificaciones en relación a válvula aórtica y arterias coronarias. Linfonodos mediastínicos de tamaño normal. Traquea y bronquios principales permeables. Pulmones bien insuflados.. No se observan focos de condensación ni masas pulmonares. No se observa derrame pleural ni pericardico. Via biliar dilatada tanto intra como extrahepática. Mide 12 mm en porta hepatis y no es posible reconocer factor causal. Vesicula biliar sobredistendida con contenido de densidad heterogénea, con aparente engrosamiento parietal en el aspecto lateral del fondo, que mide 15 x 6mm.

IMPRESIÓN DIAGNÓSTICA:
Ateromatosis aórtica y coronaria. Pequeñá imagen sugerente de trombo en arco aórtico, de aspecto antiguo. Sobredistensión vesicular, con contenido endoluminal heterogéneo y posible lesión polipoídea.